INFORME DE TC DE TÓRAX

HALLAZGOS:
Se confirma enfermedad pulmonar difusa caracterizada por aumento de atenuación en vidrio esmerilado de distribución al azar (sin predominio cortical o central), así como tampoco un predominio en el eje cráneo caudal. En algunas zonas esto se asocia a bronquiolectasias por tracción y retículo intra lobulillar que sugiere fibrosis. En ambos lóbulos inferiores se observa 3 pequeñas formaciones quísticas no mayores de 1 cm. de diámetro. No se observa focos de condensación. No se observa derrame pleural. El árbol traqueo bronquial principal se observa permeable. Abundantes placas calcificadas en las paredes aórticas. El tronco de la arteria braquiocefálica derecha se observa tortuoso. No se observa linfonodos mediastínicos aumentados de tamaño. Cámaras cardíacas de tamaño normal.

IMPRESIÓN:
Enfermedad pulmonar difusa con elementos de fibrosis, sin atributos de especificidad. La ausencia de panalización la excluye como un patrón típico de UIP